Tomografía computada de tórax
Hallazgos: Se logra adecuado contraste a nivel de arteria pulmonar y ramas segmentarias. Defecto de llene en arteria segmentaria para del segmento basal posterior derecho. Arteria pulmonar a nivel de la bifurcación de calibre normal. Cámaras cardiacas de tamaño normal, sin desviación de septo y con relación VD/VI menor a 1. Árbol tráqueo-bronquial principal permeable. Grandes vasos mediastínicos de trayecto y calibre normal. Pulmones bien insuflados. Enfisema paraseptal en lóbulo superior derecho. Múltiples imágenes de condensación peribroncovascular y periféricas, con áreas de vidrio esmerilado, sin desarrollo de elementos fibróticos. Algunas condensaciones con broncograma aéreo y bronquiectasias periféricas bilaterales. Nódulos de 8 mm en segmento lateral del lóbulo medio y de 9 mm basal posterior izquierdo. No se observa derrame pleural. Adenopatías hiliares bilaterales, paratraqueales y subcarinales de hasta 16 mm.
Impresión diagnóstica: Tromboembolismo pulmonar de rama segmentaria basal derecha, sin signos de sobrecarga del ventrículo derecho. Enfermedad pulmonar difusa, con condensaciones y vidrio esmerilado periférico y peribroncovascular, dentro del diagnóstico diferencial se puede considerar neumonía por hipersensibilidad crónica, sin poder descartar origen neoplásico. Adenopatías mediastínicas y perihiliares.